TC de tórax
Hallazgos: Árbol tráqueo-bronquial principal permeable. Engrosamiento bronquial. Condensación con disminución de volumen de los segmentos basales del lóbulo inferior derecho, junto a otro foco periférico de base pleural en el segmento anterior del lóbulo superior derecho y condensación nodular de 14 mm en el segmento anterior del LSI (imagen 115). Atelectasias lineales en los lóbulos superiores, medio e inferiores. Derrame pleural derecho leve asociado a derrame intracisural, realce lineal tenue de las hojas pleurales. Drenaje pleural derecho percutáneo multi propósito con extremo en base derecha. Corazón de tamaño normal. Pericardio sin alteraciones. Grandes vasos mediastínicos de trayecto y calibre normal. Adenopatía paratraqueal alta derecha de 10 mm y linfonodos mediastínicos aumentados de tamaño. Adenopatía de 5mm mamaria interna derecha. Esqueleto sin lesiones infiltrativas.
Impresión: Focos de condensación en ambos pulmones según lo descrito, de etiología infecciosa. Condensación nodular en el LSI, de aspecto sospechoso, que se sugiere controlar con tomografía. Derrame pleural derecho leve, asociado a derrame cisural. Adenopatía paratraqueal derecha y mamaria interna derecha.